Informe de TC de tórax
Hallazgos: Árbol traqueo-bronquial principal permeable. No se observa imágenes de condensación. Disminución de tamaño de la mayoría de los nódulos pulmonares sólidos bilaterales que se controlan, a modo de ejemplo el nódulo del lóbulo superior izquierdo que actualmente mide 15 mm, antes medía 17 mm (Imagen 166), el nódulo del lóbulo inferior izquierdo que media 15 mm, en control actual mide 12 mm (imagen 247), y el nódulo del segmento superior del lóbulo inferior derecho que antes medía 10 mm, en control actual mide 8 mm (imagen 203). No han aparecido otros nódulos pulmonares sospechosos mayores de 3 mm. Superficies pleurales y pericardio sin alteraciones. Corazón de tamaño normal. Grandes vasos mediastínicos de trayecto y calibre normales. No se identifican linfonodos mediastínicos ni hiliares mayores a 10 mm. No se observan lesiones óseas infiltrativas evidentes. Cambios degenerativos de la columna dorsal. Reservorio de quimioterapia en pared torácica anterior derecha, con extremo distal en vena cava superior. Pequeño nódulo tiroideo izquierdo de 8 mm.
Impresión: Disminución de tamaño de los nódulos pulmonares metastásicos. No han aparecido nuevos nódulos pulmonares.